TC de tórax
Hallazgos: Árbol traqueobronquial principal permeable. Engrosamiento de de las paredes bronquiales. Nódulos sólidos de 3 y 2 mm en segmento apicoposterior del LSI (imagen 55 y 79). Nódulo sólido poligonal pericisural dercho de 3 mm con aspecto de linfonodo. Parénquima pulmonar sin imágenes de condensación. Superficies pleurales pericardio sin alteraciones. Corazón de tamaño normal. Grandes vasos mediastínicos de trayecto y calibre conservado. Linfonodos mediastínicos de tamaño conservado. No se observa lesiones óseas traumáticas ni destructivas. Cambios degenerativos de los cuerpos vertebrales dorsales medios y bajos y fusión de cuerpos vertebrales cervicales inferiores. Tiroides aumentada de tamaño, con un nódulo heterogéneo de 32 mm que se extiende al mediastino superior.
Impresión: Pequeños nódulos pulmonares izquierdos, inespecíficos. Bocio nodular.